Hallazgos: No se observa hematoma intramural ni flap de disección. Placas de ateroma parcialmente calcificadas en arco distal y aorta descendente proximal. Troncos supraaórticos, tronco celíaco, arteria mesentérica superior y arterias renales permeables en su origen. Medidas de la aorta (estudio gatillado): Segmento Medida (mm) Anillo valvular aórtico 30 x 21 Porción sinusal 41 x 40 x 35 Unión sino-tubular 36 x 35 Aorta ascendente proximal 37 x 38 Aorta ascendente distal 30 x 31 Arco aórtico transverso 37 x 31 Arco aórtico distal 30 x 28 Istmo 26 x 27 Aorta descendente 26 x 24 Aorta infradiafragmática 28 x 27 Aorta nivel tronco celíaco 26 x 26 Aorta nivel arteria mesentérica superior 24 x 22 Aorta nivel arterias renales 20 x 17 Aorta infrarrenal 18 x 17 Tronco de la arteria pulmonar de 21 mm de diámetro. Corazón de tamaño normal. No se observa derrame pericárdico. Linfonodos mediastínicos de tamaño normal. Superficies pleurales y pericardio sin alteraciones. Árbol traqueo-bronquial principal permeable. Pulmones adecuadamente insuflados, sin imágenes de condensación ni nódulos. Esqueleto torácico sin lesiones. Calcificaciones esplénicas.
Impresión: Dilatación de la porción sinusal de la raíz aórtica. Ateromatosis aórtica.